TC de tórax
Hallazgos: Árbol traqueobronquial principal permeable. Parénquima pulmonar adecuadamente insuflados, sin imágenes de condensación, ni nódulos sospechosos. Corazón y grandes vasos del mediastino de calibre y trayecto normales. No observo derrames pleural, ni pericárdico. No hay linfoadenopatías hiliares ni mediastínicas. Reservorio subcutáneo en pared torácica superior derecha con extremo de catéter en vena cava superior. No observo lesiones óseas destructivas.
Impresión: Sin evidencia de diseminación torácica.